Descripción de hallazgos:
Árbol traqueobronquial principal permeable. Múltiples focos de vidrio esmerilado y condensaciones parcheados bilaterales, de distribución periférica, que comprometen todos los lóbulos pulmonares, de predominio en lóbulos inferiores. Se identifica además engrosamiento septal con apariencia de empedrado en la periferia del lóbulo superior derecho. Nódulo pulmonar sólido calcificado de 5 mm en el segmento apicoposterior del lóbulo superior izquierdo, asociada a calcificación de la pleura en este mismo nivel, de aspecto residual. Las superficies pleurales restantes y pericardio sin alteraciones. Corazón de tamaño normal. Grandes vasos mediastínicos de trayecto calibre normal. No se identifican linfonodos mayores 10 mm. No se identifican lesiones óseas de aspecto agresivo.

Impresión:
Neumonía multifocal con patrón sugerente de COVID-19.